Tomografía computada de tórax
Hallazgos: Leve artefacto de movimiento respiratorio. Vía aérea principal permeable. No se observan imágenes de condensación. Pequeños nódulos pulmonares derechos, menores de 3 mm. Leve derrame pleural bilateral asociado a fenómenos atelectásicos de los lóbulos inferiores. No se observa neumotórax. Masa sólida que compromete gran parte de los planos blandos de la pared torácica anterior y del mediastino anterior, con áreas hipodensas en su espesor, que contacta el plano dérmico, ejerce leve efecto de masa sobre las estructuras mediastínicas adyacentes y envuelve el esternón y los arcos costales anteriores sin producir fenómenos de osteolisis. Linfonodos supraclaviculares, cervicales y mediastínicos superiores bialterales aumentados de tamaño hasta 22 mm a nivel supraclavicular derecho. En las regiones paravertebrales también se observan lesiones nodulares sólidas, la mayor de ellas de 29 mm. Grandes vasos mediastínicos de calibre conservado. Corazón de tamaño normal. Leve derrame pericárdico.
Impresión: Gran masa sólida de la pared torácica anterior y del mediastino anterior que puede corresponder a un sarcoma granulocítico (cloroma). Nódulos sólidos paravertebrales que impresionan en el mismo contexto. Adenopatías supraclaviculares, cervicales y mediastínicas superiores. Leve derrame pleural bilateral y leve derrame pericárdico.